HALLAZGOS:
Tráquea y bronquios principales permeables. Discreto aumento de grosor de las paredes bronquiales y algunas imágenes de impactación mucosa bronquial en el LID. Enfisema centrolobulillar de moderada cuantía y paraseptal, sin cambios. Pequeños nódulos bilaterales con características de linfonodos intrapulmonares (poligonales y adosados a la pleura), sin cambios. No se observa foco de condensación. Tráquea y bronquios principales permeables. Estructuras vasculares mediastínicas de trayecto y calibre normales. Escasas placas calcificadas en las paredes aórticas. No se observa linfonodos mediastínicos aumentados de tamaño. Corazón de tamaño normal. Pericardio fino.

IMPRESIÓN DIAGNÓSTICA:
Enfisema centrolobulillar y paraseptal. Pequeños nodulos pulmonares con características de linfonodos intrapulmonares, sin cambios. Ateromatosis aórtica.